TOMOGRAFÍA COMPUTADA DE TÓRAX
HALLAZGOS: Examen técnicamente adecuado, con buena opacificación de la arteria pulmonar y sus ramas. No se observan defectos de llene en el árbol arterial pulmonar compatibles con trombos. Tronco de la arteria pulmonar de 25 mm de diámetro. Cámaras cardiacas de tamaño conservado, con relación VD/VI < 1. No se aprecia derrame pericárdico. Grandes vasos mediastínicos de calibre normal. Escasa ateromatosis calcificada aórtica. Adenopatías perihiliares bilaterales, subcarinales y paratraqueales inferiores de hasta 11 mm de diámetro menor. No se observa derrame pleural. Vía aérea principal permeable, con leve engrosamiento bronquial difuso y algunas imágenes de impactación mucosa. Condensación - atelectasia en el segmento lateral del lóbulo medio y foco de condensación parcialmente definido en el segmento apical del lóbulo superior derecho, asociados a opacidades nodulares en vidrio esmerilado bilaterales, parcialmente confluentes en los segmentos basales inferiores derechos. No se identifican nódulos pulmonares mayores de 5 mm. Esqueleto torácico sin lesiones óseas evidentes.
IMPRESIÓN: Sin evidencia tromboembolismo pulmonar. Imágenes de condensación multifocales y opacidades nodulares en vidrio esmerilado bilaterales, asociadas a leve engrosamiento bronquial y adenopatías mediastínicas, posiblemente en contexto inflamatorio - infeccioso. Se sugiere controlar evolución para descartar proceso proliferativo.